TOMOGRAFÍA COMPUTADA DE TÓRAX
ANTECEDENTES CLÍNICOS: Sospecha de filtración esofágica, tumor mediastínico operado. Se compara con tomografía del 24 de octubre.
HALLAZGOS: Vía aérea principal permeable. No se observa focos de condensación. Persiste nódulo sólido peribroncovascular del lóbulo superior izquierdo, sin cambios. Derrame pleural derecho moderado, con algunos contornos convexos, lo que sugiere organización. Leve neumotórax derecho, menor que en examen previo. Derrame pleural laminar izquierdo. Atelectasia parcial de la región basal del pulmón derecho. Leve engrosamiento septal derecho, de aspecto congestivo. Grandes vasos mediastínicos de calibre conservado. Tras la administración de medio contraste por vía oral no se observa infiltraciones hacia el mediastino. Sonda enteral avanzada a estómago. Pequeñas adenopatías mediastínicas. Leve cantidad de líquido y aumento de densidad del tejido adiposo del mediastino anterior, de aspecto postquirúrgico, sin delimitarse colecciones. Catéter yugular derecho con extremo distal en aurícula derecha. Nódulos tiroideos bilaterales. Cambios quirúrgicos en el pulmón derecho y en el mediastino a derecha. Tubo pleural derecho con extremo distal proyectado en la región hiliar. Prácticamente se ha resuelto el enfisema de partes blandas de la pared torácica. Alambres de esternotomía continuos. Fracturas costales anteriores derechas sin desplazamiento significativo y fractura del tercio medio del cuerpo esternal.